Informe de TC de tórax
Descripción de hallazgos: Vía aérea principal permeable. No se observa focos de condensación ni nódulos de morfología sospechosa. Enfisema paraseptal leve y centrolobulillar moderado. No se observa derrame pleural. Tiroides aumentada de tamaño, con nódulos bilaterales. Grandes vasos mediastínicos de calibre normal. Calcificaciones en el origen de los troncos supraaórticos. Corazón de tamaño normal. Calcificaciones en arterias coronarias. No se observa derrame pericárdico. No se identifica adenopatías. Sonda enteral avanzada a abdomen. Sin lesiones óseas de carácter agresivo. Nódulos hipodensos renales derechos y hepáticos, que pueden corresponder a quistes.
Impresión: Enfisema pulmonar. Bocio nodular. Ateromatosis coronaria y de troncos supraaórticos.